Hallazgos:
Árbol traqueobronquial principal permeable. Engrosamiento bronquial difuso y signos de impactación mucosa más marcados en el lóbulo medio y lóbulo inferior izquierdo. Foco de condensación - Atelectasia en segmentos basales posterior bilateral del lóbulo inferior izquierdo. Enfisema centrilobulillar destructivo avanzado y paraseptal sustancial. Atelectasias subsegmentarias en ambos lóbulos superiores. No se observan nódulos sospechosos. Mínimo derrame pleural bilateral laminar. Corazón de tamaño normal. No se observa derrame pericárdico. Dilatación del arco aórtico alcanzando los 32 mm de diámetro, con una extensión de aproximadamente 40 mm. restantes grandes vasos mediastínicos de calibre trayecto normales. Ateromatosis cálcica aórtica. Adenopatía hiliar derecha de 11 mm. Esqueleto torácico sin lesiones expectoración. Dilatación del esófago en forma difusa, con contenido hidroaéreo.

Impresión diagnóstica:
Focos de condensación - Atelectasia basal izquierda, de probable origen inflamatorio - Infeccioso. Severo enfisema pulmonar. Mínimo derrame pleural bilateral. Dilatación aneurismática del arco aórtico. Ateromatosis cálcica aórtica. Dilatación esofágica.